INFORME DE TC DE TÓRAX

DESCRIPCIÓN DE HALLAZGOS:
Árbol traqueo-bronquial principal permeable. Condensacion - atelectasia, bibasal, afectando especialmente segmentos basales posterior y lateral a derecha. Opacidades en vidrio esmerilado mal definidas, en el lóbulo medio segmento lateral, y lóbulo superior izquierdo en su segmento ápico-posterior y lingular superior. Se ha hecho evidente neumotórax de moderada cuantía a derecha.Pigtail en relación a receso costofrénico lateral derecho, previamente sólo era evidente derrame pleural. Moderado derrame pleural bilateral, mayor a izquierda. Corazón aumentado de tamaño. Grandes vasos mediastínicos de trayecto y diámetro normales. Calcificaciones marginales de plano valvular aórtico. Grandes vasos con contenido hipodenso. Adenopatía pretraqueal superior derecha de 17mm de eje menor. Sonda esofágica avanzada hasta cuerpo gástrico, donde se pliega, siguiendo un curso ascendente y localizando su extremo distal en el fondo gástrico. Esqueleto torácico sin lesiones traumáticas ni infiltrativas evidentes. Enfisema de las partes blandas en región cervical, hombro derecho y dorsal derecho en relación a trayecto de pigtail. Incidentalmente, signos de daño hepático crónico,esplenomegalia, colecistolitiasis, ascitis.

IMPRESIÓN:
Hidroneumotórax derecho. Moderado derrame pleural izquierdo. Condensacion - atelectasia, bibasal, mayor a derecha. Adenopatía pretraqueal superior derecha. Signos tomográficos de anemia severa. Se avisa a Dr. [NOMBRE] personalmente (Unidad coronaria) al revisar las imágenes el día 31.07.2016 a las 13:20 hrs.